Informe de TC de tórax

Hallazgos:
El examen confirma hipoplasia de los músculos pectoral mayor y pectoral menor a derecha, que son marcadamente asimétrico con respecto a los contralaterales. En cuanto a la estructura ósea del tórax no se observan alteraciones en especial no se demostró malformaciones costales ni condrales. Tráquea y bronquios principales permeables, pulmones bien insuflados, sin imágenes de condensación. Corazón y grandes vasos del mediastino de calibre y trayecto normal, timo de tamaño y densidad normal para la edad. No hay adenopatías mediastínicas. Como hallazgo incidental, en las imágenes de abdomen superior, se observa múltiples cálculos calcificados de pequeño tamaño en la vesícula.

Impresión:
Hipoplasia pectoral derecha. Colelitiasis.